TOMOGRAFÍA COMPUTADA DE TÓRAX
DESCRIPCIÓN DE HALLAZGOS: Vía aérea principal permeable. No se observan focos de condensación. Nódulo sólido de 5 mm (imagen 247) en el segmento basal anterior del lóbulo inferior derecho. No se observa derrame pleural. Corazón de tamaño normal. No se observa derrame pericárdico. Ateromatosis coronaria. Grandes vasos mediastínicos de calibre normal, con ateromatosis aórtica y de vasos supraaórticos. No se observan adenopatías. No se identifican lesiones óseas traumáticas ni destructivas. Hígado de contorno tenuemente nodular, con hipertrofia del caudado y disminución difusa de su densidad. Adenopatía en el hilio hepático de 14 mm. Pequeña calcificación de 2 mm en el seno renal izquierdo, impresiona de origen vascular.
IMPRESIÓN DIAGNÓSTICA: Examen sin evidencia de neumonía. Nódulo sólido en el lóbulo inferior derecho, indeterminado. Ateromatosis aortocoronaria y de vasos supraaórticos. Algunos signos de daño hepático crónico, asociado a esteatosis. Adenopatía en el hilio hepático.